TC de tórax
Hallazgos: Tráquea y bronquios principales permeables y de calibre normal. En el segmento lateral y posterior del lóbulo inferior derecho se observa una masa 4,2 x 3,1 cm de diámetro, lobulada, que contacta ampliamente la superficie, sin evidente invasión de la pared o superficie costal. Esta masa presenta estructura heterogénea con uso de contraste endovenoso. No se observan otras masas ni nódulos pulmonares. Grandes vasos de configuración y calibre conservado. Ateromatosis aórtica. Corazón de tamaño normal. No se observa linfonodos mediastínicos o hiliares aumentados de tamaño. En la región axilar izquierda se observan linfonodos aumentados de tamaño, el mayor de ellos de 2,3 cm. Nódulo tiroideo derecho de 1,4 cm de diámetro aproximadamente. Quiste renal izquierdo. Glándulas supra renales normales.
Impresión: Masa pulmonar en el lóbulo inferior derecho de aspecto neoplásico. Por los hallazgos no es posible definir si corresponde a una metástasis única o un primario pulmonar. Adenopatías axilares izquierdas. Nódulo tiroideo.